ANTECEDENTES CLÍNICOS: CA de colon etapa 4 en tratamiento con quimioterapia.
HALLAZGOS: Tráquea y bronquios permeables. No se observan focos de condensación o nódulos sospechosos. Pequeña opacidad parenquimatosa basal izquierda de aspecto residual. No se observa derrame pleural. Las adenopatías mediastínicas e hiliares tienen leve menor tamaño. P.ej. La adenopatía paraaórtica de 8 mm mide 7 mm y hiliar izquierda de 16 mm, mide 14 mm. Corazón y grandes vasos sin cambios. No se observan lesiones óseas.
IMPRESIÓN: Leve disminución de tamaño adenopatías mediastínicas e hiliares izquierdas. Resto del estudio sin variaciones.